TC de tórax

Descripción de hallazgos:
Vía aérea central principal permeable. No se identifican imágenes de condensación. Pequeño nódulo calcificado apical derecho, benigno. Nódulo de morfología poligonal en segmento basal lateral del lóbulo inferior izquierdo (imagen 294) con aspecto de un linfonodo intrapulmonar. Finas líneas atelectásicas basales posteriores izquierdas. Superficies pleurales y pericardio sin alteraciones. Corazón de tamaño normal. Grandes vasos mediastínicos de calibre y trayecto conservados. Linfonodos mediastínicos e hiliares de tamaño conservado. Esqueleto torácico sin lesiones de aspecto agresivo evidentes.

Impresión:
Estudio sin hallazgos patológicos significativos.